TOMOGRAFÍA COMPUTADA DE TÓRAX

HALLAZGOS:
Aneurisma sacular en el aspecto anterior de la aorta ascendente de 63 x 64 en sus diámetros transverso y anteroposterior, extendiéndose por una distancia de 85 mm, con cuello de 73 mm. La aorta ascendente distal al aneurisma mide27 mm. En la pared lateral derecha del aneurisma se identifica pequeña deformidad sacular de 14 mm. Troncos supraaórticos de calibre normal. Medidas de la aorta: Anillo valvular aórtico: 23 mm Porción sinusal: 33 mm Unión sino-tubular: 25 mm Aorta ascendente: 63 x 64 mm Aorta ascendente distal: 25 mm Tronco de la arteria pulmonar de 22 mm de diámetro. Corazón de tamaño normal. Linfonodos mediastínicos de tamaño normal. Clips metálicos postquirúrgicos en mediastino. Superficies pleurales y pericardio sin alteraciones. Árbol traqueo-bronquial principal permeable. Pulmones adecuadamente insuflados, sin imágenes de condensación ni nódulos. Esqueleto torácico sin lesiones traumáticas ni destructivas. Asas metálicas de estereotomía en esternón. Incidentalmente en la cola del páncreas se identifican dos lesiones quísticas de hasta 16 mm. No hay dilatación el conducto de Wirsung.

IMPRESIÓN:
Aneurisma sacular de la aorta ascendente. Lesiones quísticas de la cola del páncreas. Se sugiere estudio dirigido.